TC DE TÓRAX

HALLAZGOS:
Árbol tráqueo-bronquial principal permeable. En el campo pulmonar derecho, se observan numerosas opacidades en vidrio esmerilado y escasos focos de relleno alveolar, con distribución central y subpleural, de predominio en lóbulo superior y medio. Dilataciones bronquiales varicosas derechas más acentuadas en lóbulo medio. Nódulo pulmonar mixto de 4 mm en segmento posterior del lóbulo superior izquierdo. (imagen 32) No se observa derrame pleural. Masa heterogénea, lobulada, bien con densidad de partes blandas en mediastino anterior de 20 mm x 30 mm. No se observa un claro plano de clivaje con el tronco venoso braquiocefálico izquierdo. Linfonodos mediastínicos aumentados de tamaño, el mayor subaórtico de 11 mm. Corazón de tamaño normal. Grandes vasos mediastínicos de trayecto y calibre normal. Ateromatosis de la aorta descendente.

IMPRESIÓN DIAGNÓSTICA:
Masa mediastínica sugerente de timoma. Alteración de parénquima pulmonar sugerente de bronquiolitis obliterativa. Bronquiectasias del LM. Opacidades en vidrio esmerilado del campo derecho sugerentes de etiología inflamatoria infecciosa, se sugiere controlar.